Informe de TC de tórax
Hallazgos: Examen limitado por artefacto de movimiento respiratorio. Vía aérea principal permeable. No se observan imágenes de condensación. Pequeño nódulo poligonal paracisural de 3 mm en segmento superior del lóbulo inferior izquierdo, posiblemente linfonodo intrapulmonar. No se observa derrame pleural ni neumotórax. Aorta ascendente mide 35 mm. Tronco de arteria pulmonar mide 26 mm. Corazón de tamaño normal. No se observa derrame pericárdico. Calcificaciones en arterias coronarias. Signos de revascularización miocárdica. Linfonodos mediastínicos de tamaño normal. Fractura del 11mo arco costal posterior izquierdo, levemente cabalgada. Alambres de esternotomía continuos. Hígado con disminución difusa de su densidad. Dilatación de la pelvis renal y de algunos cálices a derecha.
Impresión: Fractura de 11mo arco costal posterior izquierdo. Ateromatosis de arterias coronarias. Esteatosis hepática difusa. Hidronefrosis derecha.